TC DE TÓRAX

HALLAZGOS:
Tráquea y bronquios permeables y de calibre normal. Signos de enfermedad pulmonar intersticial con opacidades lineales periféricas, retículo intralobulillar, bronquiectasias y bronquioloectasias por tracción. Escasos focos de vidrio esmerilado. Leve predominio inferior de las alteraciones descritas. Escasas áreas de panalización. Leve enfisema pulmonar paraseptal. No se observa atrapamiento aéreo. No se observan nódulos pulmonares. Grandes vasos de configuración normal. La aorta ascendente mide 32 mm, la descendente 29 mm. El tronco de la arteria pulmonar mide 26 mm. Placas de ateroma en aorta descendente y cayado aórtico. Placas calcificadas en arterias coronarias. Corazón de tamaño normal. Linfonodos hiliares y mediastínicos de tamaño normal. Glándulas suprarrenales sin alteraciones. Enfermedad degenerativa de columna dorsal.

IMPRESIÓN:
1. Enfermedad pulmonar intersticial con evidencia de fibrosis. Por sus características puede corresponder a una UIP o una NSIP variedad fibrosa. 2. Leve enfisema pulmonar. 3. Ateromatosis aórtica y de arterias coronarias.